Descripción de hallazgos: Árbol tráqueo-bronquial principal permeable. Grandes vasos mediastínicos de trayecto y calibre normal. Pulmones adecuadamente insuflados, sin imágenes de condensación. Se observan importantes cambios a nivel bronquial e intraparenquimatoso pulmonar. Hay presencia de opacidades lineales y reticulares heterogéneo, de predominio basal. Existe el signo de panal de abeja en periferia de ápices y ocupando gran parte de bases pulmonares. Además hay engrosamiento reticulo-intralobulillar y bandas parenquimatosas, asociado a interfases irregulares. Imágenes en vidrio esmerilado perilesionales. Se observan en ambas bases bronquiectasias por tracción. En los lóbulo superiores algunas imágenes quisticas que son sospechosas de corresponder a enfisema agregado. No se observa derrame pleural. No se observa linfonodos mediastínicos aumentados de tamaño. Corazón de tamaño normal. Calcificaciones en arco aórtico y aorta descendente.
Impresión: Hallazgos compatibles con enfermedad pulmonar intersticial fibrosa con patrón de Neumonia Intersticial Usual (UIP).